TC de tórax
Hallazgos: Cateter de quimioterapia con su extremo distal en vena cava superior. Árbol tráqueo-bronquial principal permeable. Grandes vasos mediastínicos de trayecto y calibre normal. Pulmones bien insuflados, sin sombras de condensación ni nódulos. No se observa derrame pleural. No se observa linfonodos mediastínicos aumentados de tamaño. Corazón de tamaño normal.
Impresión: Examen sin evidencias de compromiso intratorácico secundario a su enfermedad de base.